Tomografía computada de tórax
Hallazgos: Tráquea y bronquios principales permeables y de calibre normal. Tubo traqueal insinuado en el bronquio fuente derecho. Enfisema de predominio centrolobulillar mayor en las regiones superiores de ambos pulmones. También en las regiones superiores se observan algunas opacidades nodulares pequeñas que sugieren una enfermedad inflamatoria de la vía aérea. Condensación en segmentos posteriores de ambos lóbulos inferiores, mayor a derecha, asociado a bandas atelectásicas. Grandes vasos de calibre normal. Ateromatosis aórtica y de arterias coronarias. En el territorio vascular pulmonar todos los vasos explorados presentan calibre normal, sin defectos de llene que sugieran tromboembolismo. Corazón de tamaño normal. No se observan linfonodos hiliares o mediastínicos aumentados de tamaño.
Impresión: Enfisema pulmonar. Condensación de regiones posteriores de ambos lóbulos inferiores mayor a derecha. Tubo traqueal insinuado en el bronquio fuente derecho. Ateromatosis aórtica y de arterias coronarias. Examen negativo para tromboembolismo pulmonar o enfermedad aórtica aguda.